Informe de TC de tórax

Hallazgos:
Árbol tráqueo-bronquial principal permeable. Grandes vasos mediastínicos de trayecto y calibre normal. Tronco de arteria pulmonar de calibre normal, mide 22mm. Pulmones bien insuflados, sin imágenes de condensación. Nódulo sólido subpleural de 5mm, en el segmento anterior del LSD, que ha aumentado de tamaño respecto a examen previo (media 2 mm) Nódulo sólido de 5mm en el segmento apicoposterior del LSI, de mayor tamaño respecto a examen previo (medía 3 mm). Nódulo sólido de 3mm en el segmento medial del LMD, sin cambios. No se observa derrame pleural. No se observa linfonodos mediastínicos aumentados de tamaño. Corazón de tamaño normal.

Impresión:
Control de nódulos pulmonares , que han aumentado de tamaño respecto a examen previo.